Informe de TC de tórax

Descripción de hallazgos:
Vía aérea central principal permeable. No se identifican imágenes de condensación ni nódulos pulmonares de aspecto sospechoso. Grandes vasos mediastínicos de calibre y trayecto conservados. Corazón de tamaño normal. Superficies pleurales y pericardio sin alteraciones. No identifico adenopatías mediastínicas ni en cadenas mamarias internas. Algunas adenopatías retropectorales bilaterales de hasta 8 mm. Linfonodos cervicales bajos y axilares bilaterales prominentes, aunque conservan su hilio graso habitual y miden hasta 10 mm en su eje menor. Esqueleto torácico sin lesiones agresivas evidentes.

Impresión:
Pequeñas adenopatías retropectorales, inespecíficas. Algunos linfonodos axilares bilaterales y cervicales bajos prominentes.